Tomografía computada de tórax

Descripción de hallazgos:
Tráquea y bronquios principales permeables. No se observan imágenes de condensación ni nódulos pulmonares mayores de 5 mm. Superficie pleural y pericardio sin alteraciones. Grandes vasos mediastínicos de calibre y trayecto normales. Corazón de tamaño normal. No se observan adenopatías mediastínicas. Esqueleto torácico sin lesiones de aspecto infiltrativas ni destructivas. Prótesis mamarias

Impresión:
Examen sin hallazgos patológicos significativos.